Hallazgos:
Árbol traqueo bronquial principal permeable. Leve engrosamiento parietal y dilatación de los bronquios principalmente en lóbulo medio y lóbulos inferiores. Pequeñas formaciones quísticas pulmonares bilaterales, posiblemente manifestación de enfisema. Atelectasias subsegmentarias bibasales asociadas a leve derrame pleural bilateral, mayor a izquierda. No observo focos de condensación ni nódulos. Corazón de tamaño normal. Leve derrame pericárdico. Grandes vasos mediastínicos de calibre y trayecto normales. Placas calcificas de ateroma aórticas y de arterias coronarias. Adenonopatía paratraqueal baja de 13 mm. Adenopatía de la cadena mamaria interna izquierda de 11 mm. Adenopatías paracardiacos derechos de hasta 17 mm. Adenopatías axilares bilaterales de hasta 17 mm en su eje corto. Adenopatía cervical baja derecha de 10 mm. Hígado de contorno nodular, con aumento relativo del tamaño del segmento caudado y lateral. Esplenomegalia, mide 16 cm de longitud. En el tercio superior del riñón derecho se observa un nódulo de 11 mm, espontáneamente hiperdenso, que puede corresponder a un quiste hemorrágico. Múltiples imágenes nodulares en el tronco celiaco, ligamento gastrohepático y retroperitoneales, sugerentes de adenopatías. Esqueleto torácico sin lesiones traumáticas ni infiltrativas evidentes.

Impresión:
Múltiples adenopatías supra e infradiafragmáticas. Considerar entre los diagnósticos diferenciales un trastorno linfoproliferativo. Leve enfisema pulmonar. Atelectasias subsegmentarias bibasales asociadas a derrame pleural bilateral leve. Leve derrame pericárdico. Signos de daño hepático crónico. Esplenomegalia. Nódulo renal derecho, sugerente de quiste hemorrágico. Ateromatosis aórtica y de arterias coronarias.